TOMOGRAFÍA COMPUTADA DE TÓRAX
HALLAZGOS: Aorta torácica de calibre y trayecto conservados en todos sus segmentos, con placas de ateroma parcialmente calcificadas y ulceraciones en aorta descendente, sin signos inflamatorios perivasculares. No se observa hematomas parietales ni flap de disección. La aorta ascendente mide 31 mm, el arco 21 mm, descendente 21 mm. El tronco de la arteria pulmonar mide 23 mm. Corazón de tamaño normal. Pericardio sin alteraciones. Calcificaciones en arterias coronarias. Árbol traqueo-bronquial principal permeable, con algunas secreciones traqueales. Tubo endotraqueal en posición alta, a 60 mm de la carina. No se observa imágenes de condensación ni nódulos sospechosos. Foco aislado de enfisema centrolobulillar en LSD. Atelectasia de segmentos basales bilaterales. Pleura sin alteraciones. Linfonodos mediastínicos de tamaño normal. Esqueleto torácico sin lesiones infiltrativas, con aumento difuso de su densidad, posiblemente en contexto de enfermedad renal crónica. Catéter yugular izquierdo con extremo en vena innominada.
IMPRESIÓN: Ateromatosis aortocoronaria, con algunas placas ulceradas en aorta descendente. Atelectasias basales bilaterales.